TC de tórax

Hallazgos:
Árbol tráqueo-bronquial principal permeable. No se observan focos de condensación ni nódulos sospechosos. Tenues densidades reticulares bilaterales en la región posterior ambos lóbulos inferiores de aspecto hipoventilatorio. Quiste enfisematoso en el lóbulo superior derecho. No se observa condensación, derrame pleural ni neumotórax Corazón de tamaño normal. Vasos mediastínicos de trayecto y calibre normal. Aorta y tronco braquiocefálico con calcificaciones parietales. No se observa linfonodos aumentados de tamaño. Mastectomía derecha. Fractura por aplastamiento de cuerpo vertebral de L1 con el muro posterior proyectado canal raquídeo. Aplastamiento cuerpo vertebral de L3 Lesión focal hepática en el lóbulo derecho. Diverticulosis de colon

Impresión diagnóstica:
Examen sin hallazgos sugerentes de diseminación en el tórax. Fractura por aplastamiento de L1 y L3. Lesión focal hepática.